Informe de TC de tórax
Hallazgos: Árbol tráqueo-bronquial principal permeable. Grandes vasos mediastínicos de trayecto y calibre normal. Ateromatosis calcica aortica. Diámetro de arteria pulmonar 27 mm, aorta ascendente 29 mm y aorta descendente 24 mm. Pulmones bien insuflados, sin imágenes de condensación. Nódulo calcificado de 2 mm en segmento apicoposterior izquierdo. No se observa derrame pleural. Adenopatía en espacio prevascular de 11 mm de diámetro menor. Adenopatía cervical inferior izquierda de 13 mm. Corazón de tamaño normal.
Impresión: Adenopatía mediastínica prevascular y cervical inferior izquierda Ateromatosis cálcica aórtica. Nódulo calcificado de naturaleza benigna.